Tomografía computada de tórax
Hallazgos: Árbol tráqueo-bronquial principal permeable. Pulmones bien insuflados, sin imágenes de nódulos. Condensación periférica en segmento basal anteromedial del LII de 33 X 10 mm, con areas de broncograma aereo, sin cavitación. No se observa derrame pleural. Grandes vasos mediastínicos de trayecto y calibre normal. Tronco de arteria pulmonar mide 22 mm. Linfonodos paratraqueales, aortopulmonar y preaorticos de hasta 5mm, sin cambios respecto a examen anterior. No se observa linfonodos mediastínicos aumentados de tamaño. Corazón de tamaño normal.
Impresión: Condensación segmentaria del LII, de menor tamaño que en examen previo. Linfonodos mediastínicos sin cambios.